INFORME DE TC DE TÓRAX
HALLAZGOS: Vía aérea principal permeable. En el segmento basal posterior del lóbulo inferior izquierdo se identifica una masa lateroaórtica de 35 x 29 x 39 mm, con realce. Hacia medial se extiende a la pleura y grasa mediastínicas, contactando ampliamente la pared de aorta descendente (85°) , mientras que hacia caudal contacta la pleura diafragmática. Compromiso pulmonar difuso caracterizado por áreas de atenuación en vidrio esmerilado, retículo con bronquiolectasias por tracción de distribución periférica y algunas focos peribroncovasculares. Algunos pequeños focos de condensación periféricos, con mayor compromiso en las bases. Tres nodulos solidos entre 5 y 11 mm de diámetro en el LII. Un nodulo solido de 5 mm en la lingula. Mínimo derrame pleural izquierdo. Corazón aumentado de tamaño con dilatación del ventrículo derecho. Escasa calcificación valvular aórtica. No se observa derrame pericárdico. Grandes vasos mediastínicos permeables y de calibre normal. Leve ateromatosis aórtica y de vasos supraaórticos. Linfonodos mediastinicos menores de 10 mm en el eje menor. En situacion paratraqueal inferior derecha se observa una imagen ovalada hipodensa de apariencia quistica de 19 mm x 23 mm. Lesiones líticas parasagitales derechas en los cuerpos vertebrales T1 y T12 de hasta 22 mm, con disrupción de la cortical ósea adyacente y realce, sin extensión al canal medular ni foraminal adyacente. Foco esclerótico parasagital derecho de 10 mm en el cuerpo vertebral T5, de aspecto no agresivo. Pequeños focos escleróticos de hasta 5 mm en la cabeza humeral izquierda, no agresivos. Mínimo neumoperitoneo, posiblemente postquirúrgico. Colección líquida de 88 x 20 x 20 mm y clips en el lecho vesicular. Nódulos suprarrenales bilaterales de hasta 15 mm a derecha, sin cambios.
IMPRESIÓN: y nódulos pulmonares en el mismo lobulo y lobulo superior ipsilateral (segmento lingular). Enfermedad pulmonar difusa fibrosante, con patrón indeterminado Mínimo derrame pleural izquierdo. Cardiomegalia leve.